Hallazgos:
Árbol traqueo-bronquial principal permeable. Moderado enfisema paraseptal y centroacinar, principalmente en lóbulos superiores. Nódulo sólido de 19 mm en segmento apical del lóbulo superior derecho, asociado a engrosamiento septal y discreto vidrio esmerilado circundantes. Se identifican otros nódulos bilaterales de menor tamaño, el mayor de 7 mm en segmento apical del lóbulo superior derecho (imágenes 41, 98, 194) No se observan imágenes de condensación. Superficies pleurales y pericardio sin alteraciones. Corazón de tamaño normal. El tronco de la arteria pulmonar mide 28 mm Extensa ateromatosis de aorta torácica. No se observan dilataciones aneurismáticas, flap de disección ni imágenes que sugieran sangrado activo. Arterias bronquiales impresionan de calibre conservado. Adenopatías hiliares derechas y mediastínicas, de hasta 13 mm en el grupo paratraqueal inferior derecho. Esqueleto torácico sin lesiones infiltrativas evidentes. Hernia hiatal por delizamiento.

Impresión:
Nódulo pulmonar sólido del lóbulo superior derecho de naturaleza indeterminada. Puede corresponder a una neoplasia primaria pulmonar. Se asocia a engrosamiento septal circundante, que pudiese corresponder a linfangitis carcinomatosa. Nódulos pulmonares bilaterales, de naturaleza indeterminada. Moderado enfisema pulmonar. Adenopatías hiliares y mediastínicas. Extensa ateromatosis de la aorta torácica.